TC DE TÓRAX
HALLAZGOS: Árbol tráqueo bronquial permeable. Dilataciones bronquiales con engrosamiento peribroncovascular en ambos lóbulos inferiores, asociadas a opacidades en vidrio esmerilado y reticulares finas de predominio perifericas y basales bilaterales. Banda atelectásica del segmento lingular. No se observan nódulos pulmonares mayores de 3 mm. Nódulo subpleural de 8 mm basal lateral del LID. No se observa derrame pleural. Grandes vasos mediastínicos de trayecto y calibre normales. Corazón de tamaño normal. Pericardio sin alteraciones. Linfonodos pre vasculares de 5 y 6 mm de diámetro menor. Linfonodo pre traqueal derecho de 7 mm. Linfonodo subcarinal de 9 mm. No observo linfonodos hiliares aumentados de tamaño.
IMPRESIÓN: Opacidades basales bilaterales de aspecto intersticial inespecifico, asociadas a signos de enfermedad de la vía aérea. Linfonodos mediastínicos aumentados de tamaño. Nodulo pulmonar del LID indeterminado.